DESCRIPCIÓN DE HALLAZGOS: Árbol tráqueo-bronquial principal permeable. Leve engrosamiento bronquial bilateral. Grandes vasos mediastínicos de trayecto y calibre normal. Elementos de enfisema pulmonar centrilobulillar bilateral leve, de predominio en los lóbulos superiores. Se identifican numerosos nódulos pulmonares sólidos bilaterales. Destacan los ubicados en el segmento basal medial del LID (imagen 254) y en el segmento basal superior del LII (imagen 191) ambos de 7 mm, otro de 5 mm en el segmento medial del LM (imagen 172 ) y de 4 mm en el segmento apical del LSD (Imagen 70). Pequeñas opacidades nodulares basales parenquimatosas que posiblemente están contexto de una osificación pulmonar idiopática. Pequeñas bandas atelectásicas subsegmentarias basales izquierdas. No se observa derrame pleural ni pericárdico. No se identifican adenopatías mediastínicas. Corazón de tamaño normal. Ganglios epipericárdicos bien delimitados, hipercaptantes de 10 y 12 mm. Ateromatosis calcificada aórtica, en el origen de los troncos supraaórticos y en arterias coronarias. No se observan lesiones torácicas traumáticas o destructivas.
IMPRESIÓN: Nódulos pulmonares bilaterales, que impresionan en el contexto de diseminación secundaria. Adenopatías para cardíaca. Leve enfisema pulmonar bilateral Ateromatosis aórtica y de arterias coronarias